TC DE TÓRAX
DESCRIPCIÓN DE HALLAZGOS: Tráquea y bronquios principales permeables. Estructuras vasculares mediastínicas de trayecto y calibre normales. Escasas placas calcificadas en las paredes aórticas. No se observa linfonodos mediastínicos aumentados de tamaño. Aumento de grosor inespecífico del tejido intersticial en ambos hilios. Corazón de tamaño normal. Pericardio fino. Moderado enfisema centrolobulillar y paraseptal no confluente. Discreto aumento de grosor de las paredes bronquiales. Escasos focos de impactación mucosa bronquial. Nódulos con características de linfonodo en el lóbulo medio y lóbulo inferior izquierdo (poligonales y adosados a la pleura).
IMPRESIÓN: Enfisema pulmonar moderado. Patología de la vía aérea caracterizada por engrosamiento parietal e impactación mucosa bronquial, posiblemente en relación a hábito tabáquico. pequeño nódulo periférico con características de linfonodo en lóbulo medio y lóbulo inferior izquierdo.